TC de tórax

Descripción de hallazgos:
Árbol tráqueo-bronquial principal permeable. Al comparar con examen anterior se observa leve disminución de focos de condensación y vidrio esmerilado. Los focos de fibrosis persisten sin variaciones significativas y algunas áreas de vidrio esmerilado no han evolucionado, lo que supone también que corresponden a fibrosis. La distribución del patrón no presenta cambios. Pequeñas bulas de pared fina en segmento basal anterior del lóbulo inferior derecho y basal posterior del lóbulo inferior izquierdo, sin cambios. No se observa derrame pleural. Opacidad subpleural derecha de aspecto postquirurgico Corazón aumentado de tamaño y tronco de arteria pulmonar con diametro de 44 mm, sin cambios. Aorta torácica de calibre conservado. Adenopatias paratraqueales derechas superiores e inferiores sin cambios.

Impresión:
Control de neumonitis por hipersensibilidad con leve disminución del vidrio esmerilado y focos de relleno alveolar. Aumento de calibre de arteria tronco de arteria pulmonar.